Informe de TC de tórax
Descripción de hallazgos: Árbol traqueo-bronquial principal permeable. Engrosamiento difuso de las paredes bronquiales. Moderado enfisema paraseptal y centroacinar bilateral. Reticulo intralobulillar asociado a bronquiectasias y bronquiolectasias por tracción, las cuales presentan distribución predominantemente periférica y con gradiente apicobasal, donde se observa además algunas áreas de panalización pero no como rasgo predominante. Se asocian a los hallazgos antes descritos extensos focos de condensación que comprometen la totalidad de los lóbulos inferiores y el lóbulo medio, los segmentos apical y posterior del lóbulo superior derecho y otro de distribución parcheada peribroncovasculares y periféricos en el lóbulo superior izquierdo. No se observan nódulos mayores a 4 mm. No se observa derrame pleural. Pericardio sin alteraciones. Corazón de tamaño normal. Grandes vasos mediastínicos de trayecto y calibre normales. Linfonodos mediastínicos e hiliares derechos levemente aumentados de tamaño. Esqueleto torácico sin lesiones.
Impresión diagnóstica: Enfisema asociado a fibrosis pulmonar, con extenso compromiso alveolar multifocal sobreagregado, que pudiera ser de origen inflamatorio - infeccioso.